HALLAZGOS: Pulmones hipoinsuflados. Tráquea y bronquios principales permeables. En ambos lóbulos superiores se identifican opacidades centrolobulillares en vidrio esmerilado, la mayoría en patrón de árbol en brote. Atelectasia subsegmentaria en el lóbulo inferior izquierdo. Leve derrame pleural izquierdo, laminar. No se observa foco de condensación. Corazón aumentado de tamaño. Pericardio sin alteraciones. Drenaje venoso anómalo de la vena pulmonar en el lóbulo superior derecho a la vena cava superior. Resto de los grandes vasos mediastínicos de trayecto conservado. El tronco de la arteria pulmonar mide 25 mm. Placas de ateroma calcificadas en aorta, ramas principales y arterias coronarias. No se identifica linfonodos mediastínicos mayores de 10 mm. En el receso costofrénico anterior derecho se identifica un cuerpo extraño con artefacto metálico de 10 mm. Clips de re-vascularización en el mediastino. Se visualizan dos alambres de esternotomía discontinuos, asociado a separación del aspecto inferior de la esternotomía, que mide hasta 11 mm.
IMPRESIÓN: Opacidades centrolobulillares en ambos lóbulos superiores, sospechoso de un compromiso infeccioso. Leve derrame pleural izquierdo y atelectasia basal izquierda. Cardiomegalia, dependiente de las cavidades derechas. Arterio-esclerosis aorto coronaria. Drenaje venoso anómalo de las venas pulmonares del lóbulo superior derecho a vena cava superior.